INFORME DE TC DE TÓRAX
DESCRIPCIÓN DE HALLAZGOS: Vía aérea principal permeable. Persiste nódulo sólido de 6 mm en el segmento superior del lóbulo inferior derecho, adyacente a la cisura mayor derecha, sin cambios en los controles. No se observa imágenes de condensación. Superficie pleural y pericardio sin alteraciones. Corazón de tamaño normal. Grandes vasos mediastínicos de trayecto y calibre conservado. Ateromatosis aórtica calcificada. Placa aterosclerótica ulcerada en el cayado aórtico sin variaciones significativas. No se identifica adenopatías mediastínicas o hiliares. Esqueleto torácico sin lesiones infiltrativas.
IMPRESIÓN: Examen sin evidencia de diseminación torácica de primario conocido. Ateromatosis calcificada aórtica. Úlcera aterosclerótica en el cayado aórtico sin variaciones significativas.